Informe de TC de tórax
Hallazgos: Árbol traqueo-bronquial principal permeable. Pulmones sin imágenes de condensación. Múltiples pequeños nódulos pulmonares bilaterales de distribución aleatoria, el mayor 5 m en el segmento superior del lóbulo inferior derecho (imagen 153), sin cambios significativos de tamaño respecto a estudio previo. No han aparecido nuevos nódulos pulmonares mayores 3 mm. Superficie pleural y pericardio sin alteraciones. Corazón de tamaño normal. Grandes vasos mediastínicos de trayecto y calibre normales. No se observa linfonodos mediastínicos aumentados de tamaño. Esqueleto torácico sin lesiones traumáticas ni destructivas evidentes. Aumento de la densidad de los cálices renales en forma bilateral, mayor a izquierda, que pudiera corresponder a microlitiasis.
Impresión: Múltiples nódulos pulmonares, estables respecto a estudio previo del 2017.